Antecedentes clínicos: Control de tumor renal izquierdo. Se compara con estudio del 15/06/2016. Antecedentes clínicos: Árbol traqueobronquial principal permeable. Pequeños nódulos traqueales calcificados, sin variaciones. No se observa focos de condensaciones ni nódulos pulmonares. Superficies pleurales y pericardio sin alteraciones. Corazón de tamaño normal. Grandes vasos mediastínicos de trayecto y calibre normal. El tronco de la arteria pulmonar mide aproximadamente 22 mm. Placas de ateroma calcificadas en aorta y arterias coronarias. No se observa adenopatías mediastínicas. El esqueleto óseo visualizado no muestra lesiones óseas infiltrativas ni destructivas.

Impresión diagnóstica:
Examen sin evidencia de diseminación torácica de tumor primario conocido. Ateromatosis aorto-coronaria.